INFORME DE TC DE TÓRAX

HALLAZGOS:
Se logra adecuado contraste a nivel de arteria pulmonar , ramas derecha, izquierda, lobares y segmentarias, en forma bilateral. Se observan defectos de llene correspondientes a trombos en el tercio distal de la arteria pulmonar izquierda, arteria interlobar y en prácticamente todas las ramas lobares bilaterales y la mayoría de las segmentarias de ambos pulmones. Arteria pulmonar a nivel de la bifurcación de calibre normal. Diámetro 29 mm. Cámaras cardiacas derechas de tamaño aumentado y con relación VD/VI mayor a 1. Árbol tráqueo-bronquial principal permeable. Grandes vasos mediastínicos de trayecto y calibre normal. Aorta ascendente 32 mm y descendente 23mm Pulmones bien insuflados, sin imágenes de condensación. Nódulo cisural mayor subpleural derecho de 3 mm. Nódulo subpleural de 4mm en la língula. Imagen quística con contenido aereo en el LSD de 8mm. No se observa derrame pleural, tampoco neumotórax. No se observa linfonodos mediastínicos aumentados de tamaño. MPRESIÓN TOMOGRAFICA: Tromboembolismo pulmonar bilateral. Signos de sobrecarga ventricular derecha. Nódulos pulmonares de naturaleza indeterminada.